TC de tórax
Hallazgos: Se obtuvo adecuado contraste de territorio arterial pulmonar con la inyección de contraste endovenoso. El tronco de la arteria pulmonar mide 2.2 cm. Se observa adecuada permeabilidad de las ramas hasta el nivel segmentario. No se observa defectos de llene que sugieran tromboembolismo. Aorta torácica de calibre normal. Corazón levemente aumentado de tamaño en forma global. Derrame pericárdico laminar. Arbol tráqueo bronquial principal permeable. Atelectasia de segmentos basales de ambos lóbulos inferiores. Derrame pleural bilateral de moderada cuantía mayor a la izquierda, en esta exploración no se demostró realces de las hojas pleurales ni signos de loculación. Hay dilatación difusa del esófago torácico el cual presenta restos de medio de contraste baritado formando un nivel hacia su tercio distal, donde además existe algunas burbujas de gas periesofágicas. No observo neumotórax ni neumoperitoneo. Vía venosa central yugular interna derecha con extremo distal a nivel de vena cava superior. En forma incidental se advierte la glándula tiroides aumentada de tamaño y de densidad tomográfica marcadamente heterogénea.
Impresión diagnóstica: Sin evidencias de tromboembolismo pulmonar actual. Atelectasia de ambos lóbulos inferiores. Derrame pleural bilateral. Dilatación del esófago en el contexto de cirugía cardial reciente.